TC DE TÓRAX

DESCRIPCIÓN DE HALLAZGOS:
Traquea y bronquios centrales permeables. Foco de consolidación del lóbulo superior derecho disminuido de tamaño, así como en área necrótica, donde se ve actualmente una diminuta cavitación, de menos de 1 cm. No se han agregado nuevos focos de consolidación. Líneas subpleurales en ambas bases pulmonares. Nódulo del lóbulo inferior izquierdo de 6 mm de diámetro. Leve engrosamientos de los septos interlobulillares evidentes en los lóbulos inferiores, mayor a derecha. En el mediastino se ve linfonodos aumentados de tamaño de ubicación paratraqueal inferior. Calcificaciones aórticas. En los cortes abdominales persiste imagen de un adenoma suprarrenal izquierdo.

IMPRESIÓN:
Disminución de tamaño de la condensación del lóbulo superior derecho. Adenopatías mediastínicas. Nódulo pulmonar del lóbulo inferior izquierdo de aspecto indeterminado. Engrosamiento de septos interlobulillares sugerentes de edema intersticial.